Tomografía computada de tórax
Hallazgos: Tráquea y bronquios principales permeables. Engrosamiento de la pared bronquial, de predominio en lóbulos inferiores. Secreciones en tráquea y bronquio principal derecho. Enfisema centrolobulillar confluente, paraseptal sustancial y panlobulillar en lóbulo inferior izquierdo y lóbulo medio. Leve retículo y bronquielectasias por tracción periféricos bibasales, de predominio a derecha. Algunos nódulos sólidos bilaterales, los de mayor tamaño, ubicados en el lóbulo medio y lóbulo inferior izquierdo (imagen 232, 346 y 223 ) de 8 mm. No se identifican imágenes de condensación. Corazón de tamaño normal. Calcificaciones en arterias coronarias. Superficies pleurales y pericardio sin alteraciones. Aumento de diámetro del tronco de la arteria pulmonar, mide 35 mm. El resto de los grandes vasos mediastínicos son de trayecto y calibre normales. Escasa ateromatosis aórtica. No se observan linfonodos mediastínicos aumentados de tamaño. Esqueleto torácico sin lesiones traumáticas ni infiltrativas evidentes. Pequeña hernia hiatal por deslizamiento. Hernia de Morgagni.
Impresión: Extenso enfisema pulmonar. Signos de enfermedad pulmonar intersticial con algunos elementos de fibrosis, con patrón de probable UIP. Nódulos pulmonares bilaterales, de naturaleza indeterminada. Aumento de diámetro del tronco de la arteria pulmonar, sugerente de hipertensión pulmonar. Pequeña hernias hiatal y de Morgagni.